TC de tórax
Descripción de hallazgos: Árbol tráqueo-bronquial principal permeable. Grandes vasos mediastínicos de trayecto y calibre normal. Calcificaciones parietales de la aorta, coronarias y válvula aórtica. Enfisema centrolobulillar de predominio en lóbulos superiores. En las bases pulmonares, el compromiso enfisematoso se asocia a densidades reticulares con bronquioloectasias por tracción lo que sugiere fibrosis. Bula en lóbulo inferior izquierdo. Extensa placa pleural calcificada en tercio inferior izquierdo No se observa derrame pleural. Dos linfonodos de 13 mm, uno pretraqueal y otro paratraqueal izquierdo. Corazón de tamaño normal.
Impresión: Ateromatosis aortica, coronaria y valvular. Enfisema pulmonar asociado a fibrosis. Placa pleural calcificada.